TC de tórax
Descripción de hallazgos: Vía aérea principal permeable. Tubo traqueal con extremo distal en bronquio fuente derecho. Contenido hipodenso heterogéneo en el bronquio para el lóbulo inferior izquierdo. Extenso compromiso alveolar bilateral caracterizado opacidades centrolobulillares en vidrio esmerilado confluentes y focos de relleno alveolar que comprometen ambos campos pulmonares, mayor en la periferia de las bases pulmonares y en el segmento lateral del lóbulo medio, así como los segmentos posteriores de los lóbulos superiores, también se observa vidrio esmerilado peribroncovascular en los lóbulos inferiores. No se observa derrame pleural ni neumotórax. Grandes vasos mediastínicos permeables y de calibre conservado. No se observa trombos en las ramas centrales de la arteria pulmonar. Corazón de tamaño normal, no se observa derrame pericárdico. No se identificaron adenopatías. Fracturas de arcos costales anteriores derechos del 1º al 4º, la del 1ª levemente impactada y las restantes con mínima angulación.
Impresión: Intubación monobronquial derecha. Compromiso alveolar multifocal, por su distribución y características considerar aspiración. Parece menos probable hemorragia alveolar. Fracturas costales anteriores derechas.